Tomografía computada de tórax

Hallazgos:
Vía aérea principal permeable. No se observa focos de condensación ni nódulos sospechosos. Superficies pleurales sin alteraciones. Corazón de tamaño normal. Pericardio sin alteraciones. Grandes vasos mediastínicos de trayecto y calibre conservado. No se observan linfonodos mediastínicos aumentados de tamaño. Linfonodo axilar izquierdo calcificado. Fracturas parcialmente consolidadas del arco posterior de la primera costilla izquierda y del arco anterior de la segunda a la quinta costilla a izquierda.

Impresión diagnóstica:
Fracturas costales izquierdas parcialmente consolidadas.